Descripción de hallazgos:
Nódulos pulmonares calcificados de aspecto benigno. Pequeños nódulos pulmonares sin cambios. Nódulo de base pleural de 10 mm en el segmento superior del LII, no visible previamente. El árbol traqueo bronquial principal se observa permeable. No se observan linfonodos mediastínicos aumentados de tamaño. Calcificaciones parietales aórticas. Finas imágenes lineales de aspecto residual en el lóbulo superior izquierdo, segmento ápico posterior. Nódulo traqueal de 13 mm que puede ser mejor caracterizado con ecografía de tiroides.

Impresión:
Nódulos pulmonares bilaterales de naturaleza indeterminada, sin cambios. Ha aparecido un pequeño nódulo pleural derecho.